TC de tórax

Descripción de hallazgos:
Tráquea y bronquios principales permeables, de calibre conservado. Traqueocele en el aspecto posterolateral de traquea proximal. Disminución de volumen relativo del pulmón derecho. Bronquiectasias quísticas y varicosas comprometiendo todos los lóbulos del pulmón derecho. En el lóbulo inferior el compromiso es predominante en el segmento superior. Algunas presentan nivel líquido en su interior. Bronquiectasias quísticas de menor cuantía en el segmento superior del lóbulo inferior izquierdo y cilíndricas en el lóbulo inferior izquierdo. Impactación mucosa de bronquios subsegmentarios en ambos pulmones. Patrón de atenuación en mosaico en ambos pulmones, con extensas áreas hipertransparentes con disminución de la trama vascular, particularmente en los lóbulos inferiores Grandes vasos de calibre conservado, permeables. No se observan linfonodos aumentados de tamaño. No se observa derrame pleural. Corazón de tamaño conservado.

Impresión:
Bronquiectasias quísticas bilaterales, mayor a derecha. La presencia de nivel líquido en el interior de ellas sugiere sobreinfección. Signos de enfermedad de la vía aérea pequeña (bronquiolitis constrictiva).